TC DE TÓRAX
HALLAZGOS: Traquea de calibre normal, con escasas secreciones. Respecto a estudio anterior, se constata la desaparición de varios nódulos pulmonares del lóbulo superior derecho y uno del lóbulo inferior izquierdo, sin evidencia de nuevos nódulos. Pequeños nódulos de distribución centro-lobulillar en los lóbulos superiores, sugerente de bronquiolitis. Grandes vasos mediastínico de calibre normal. Corazón de tamaño conservado. No se observa derrame pericárdico. No se observan adenopatías mediastínicas, hiliares ni parietales. No se observa derrame pleural ni neumotórax. Estructura ósea sin hallazgos relevantes que consignar. Lesión focal hepática en el lóbulo derecho de 16 mm, sin cambios. Pequeña hernia de Bochdalek izquierda. Linfonodos axilares levemente aumentados de tamaño, sin variaciones.
IMPRESIÓN: Control de nódulos pulmonares, con desaparición de algunos de ellos y sin evidencias de nuevos nódulos. Pequeños nódulos centrolobulillares, probablemente secundarios al uso del tabaco.